Descripción de hallazgos:
Árbol traqueo-bronquial principal permeable. Algunas bronquiectasias cilíndricas de predominio en el segmento posterior del lóbulo superior derecho. Pulmones adecuadamente insuflados, sin imágenes de condensación ni nódulos mayores de 6 mm. Atelectasias subsegmentarias en el segmento medial. Pequeño linfonodo en la cisura oblicua mayor derecha. Superficies pleurales y pericardio sin alteraciones. Corazón de tamaño normal. Grandes vasos mediastínicos de calibre normales. Como variante anatómica en la arteria carótida común nace del tronco braquiocefálico. No se observan linfonodos mediastínicos aumentados de tamaño. Esqueleto torácico sin lesiones.

Impresión:
Bronquiectasias cilíndricas en el segmento posterior de lóbulo superior derecho.